Hallazgos: Árbol tráqueo bronquial principal permeable. Leve dilatación de la aorta ascendente mide 4 cm en su eje mayor, sin cambios. Aorta descendente y tronco de la arteria pulmonar de calibre normal. Ausencia del tronco venoso braquiocefálico izquierdo, con vena cava superior y tronco braquiocefálico derecho permeables. Pequeña condensación del segmento basal posterior del lóbulo inferior derecho, asociado a una atelectasia subsegmentaria basal posterior. Atelectasia de segmentos basales del lóbulo inferior izquierdo y subsegmentaria lingular. Extenso engrosamiento nodular pleural izquierdo, de hasta 21 mm, de predominio basal, heterogéneo luego del uso de contraste endovenoso, asociado a leve disminución de volumen pulmonar. En la lesiones están distribuidas en casi toda la superficie pleural, sin sobrepasar el limite de la pared costal. En la región basal y medial invade la crura y se extiende hacia el canal medular a través del foramen intervertebral T11-T12, contactando el saco tecal y desplazando la levemente la médula hacia contralateral, sin invasión intradural. Presenta erosión cortical de la cara anterior de cabeza de la 12° costilla izquierda. En la región superior envuelve a la arteria subclavia izquierda, en 180°, extendiéndose hacia el aspecto superior del cayado aórtico. Masas y nódulos paracardiacos izquierdas, de hasta 32 mm. Ya no se identifica el conglomerado de adenopatías supraclaviculares izquierdas identificadas en el examen previo. No se observa derrame pleural ni neumotórax. Corazón de tamaño normal. Ya no se observa derrame pericárdico. Suturas de esternotomía continuas. Reservorio de quimioterapia en región pectoral derecha. Ascenso del hemidiafragma izquierdo. Edema de la pared torácica izquierda.
Impresión diagnóstica: Extenso engrosamiento pleural nodular izquierdo compatible con compromiso secundario pleural de su enfermedad neoplásica (carcinoma tímico), con signos de invasión de la crura diafragmática y extensión al canal medular a nivel de T11-P12. Ausencia quirúrgica del tronco venoso braquiocefálico izquierdo. Sin evidencia de trombosis de vena cava superior.